Descripción de hallazgos:
Árbol tráqueo-bronquial principal permeable. Grandes vasos mediastínicos de trayecto y calibre normal. Vasos subclavios tortuosos. Placas cálcicas en aorta y carótidas comunes. Anastomosis esófagogastrica a nivel del manubrio esternal. Remanente esofágico y estómago con contraste endoluminal. Extravasación de contraste desde la anastomosis hacia anterior que determina una fístula comunicada con la piel y hacia posterior por detrás de la traquea. En situación levemente inferior se observa líquido y gas en el mediastino adyacente al ascenso gástrico y una pequeña colección de 38 mm de aspecto hemático, adyacente a estómago, en el mediastino anterior e inferior. Importante enfisema subcutáneo de predominio derecho. Derrame pleural bilateral leve mayor a izquierda, asociada a atelectasia pasiva de segmentos basales, con signos de leve loculación a derecha. Pulmones hipoinsuflados. No se observan nódulos. No se observa linfonodos mediastínicos aumentados de tamaño. Corazón de tamaño normal. Cateter venoso central en vena cava superior.

Impresión:
Anastomosis esofagogástrico fistulizada a la piel y al mediastino. Pequeña colección en mediastino anterior e inferior de aspecto hemático Derrame pleural bilateral leve a derecha. Enfisema subcutáneo.